TC de tórax

Hallazgos:
Árbol traqueo bronquial principal permeable. No se observa imágenes de condensación. Nódulo sólido de 8 mm en la región subpleural del segmento basal lateral del lóbulo inferior derecho (imagen 261, serie 3), sin cambios respecto a examen previo. Dos pequeños nódulos calcificados basales posteriores izquierdos, sin cambios respecto a examen previo. Superficies pleurales y pericardio sin alteraciones. Corazón de tamaño conservado. Grandes vasos mediastínicos de trayecto y calibre conservados. No se observa linfonodos mediastínicos o hiliares aumentados de tamaño. Espondilosis dorsal, resto de esqueleto torácico sin lesiones traumáticas ni infiltrativas evidentes. Catéter de reservorio en región pectoral derecha, con catéter con extremo distal en aurícula derecha.

Impresión:
Nódulos pulmonares bilaterales sin cambios respecto a estudio previo.